Informe de TC de tórax

Hallazgos:
Solución de continuidad de las partes blandas de la pared torácica izquierda, a nivel de la 9ª vértebra torácica, identificándose leve aumento de volumen y algunas burbujas en los músculos; erector de la columna, serrato posterior inferior y dorsal ancho izquierdos. No se observan imágenes sugerentes de sangrado activo, hematomas ni colecciones. No se observan defectos de llene en el árbol arterial pulmonar principal compatibles con trombos. Corazón de tamaño normal, sin derrame pericárdico. Grandes vasos mediastínicos de calibre normal. No se observan adenopatías mediastínicas. No se observa derrame pleural ni neumotórax. Árbol traqueobronquial principal permeable. No se identifican focos de condensación ni nódulos sospechosos. No se observan lesiones óseas traumáticas ni de aspecto agresivo.

Impresión diagnóstica:
Herida cortante de la pared del hemitórax izquierdo, sin compromiso intratorácico.